Informe de TC de tórax

Hallazgos:
Árbol tráqueo-bronquial principal permeable. Secreciones en el lumen de la tráquea. Pulmones sin imágenes de condensación. Engrosamiento septal focal en el segmento basal posterior del lóbulo inferior izquierdo, inespecífico, sin cambios. Imágenes aisladas de enfisema centrolobulillar. Nódulo en vidrio esmerilado de 6 mm en el segmento lateral del lóbulo medio (imagen 247 serie I). Pequeños nódulos cisural menor derecho de 2 mm (imagen 212 serie I) y subpleural del segmento lateral del lóbulo medio (imagen 242), de 3 mm. Corazón de tamaño normal. Grandes vasos mediastínicos de trayecto y calibre normales. No se observa linfonodos mediastínicos mayores de 10 mm. Esqueleto torácico sin lesiones traumáticas ni infiltrativas evidentes. Reservorio pectoral izquierdo con catéter con extremo distal proyectado en aurícula derecha.

Impresión diagnóstica:
Nódulos pulmonares derechos de naturaleza indeterminada, sin cambios. Mínimo enfisema pulmonar.